TC de tórax
Hallazgos: Arbol tráqueo bronquial principal permeable, con leve engrosamiento de las paredes bronquiales, especialmente en lóbulos inferiores, mayor a izquierda. Disminución de volumen del lóbulo inferior izquierdo, asociado a densidades lineales e imágenes reticulares de aspecto residual, más evidente que en estudio previo. No se observa focos de condensación, ni evidencia de fibrosis pulmonar. Grandes vasos de trayecto y calibre conservados, con extensas calcificaciones parietales aórticas y de ramas principales. Extensas calcificaciones en arterias coronarias, con imágenes de puentes coronarios. Suturas metálicas de esternotomía, continuas. Nódulo calcificado de 3 mm en el segmento apical del lóbulo superior derecho, benigno. Engrosamiento pleural a nivel del aspecto posterolateral del lóbulo inferior izquierdo. Calcificaciones pleurales derechas de hasta 8 mm. No se observa derrame pleural. Corazón de tamaño conservado. No se observa linfonodos mediastínicos aumentados de tamaño. En el riñón izquierdo se identifica una imagen quística exofítica de 28 mm, con calcificaciones gruesas en su espesor y una imagen nodular de aspecto sólido exofítica de 12 mm. Nódulo espontáneamente hiperdenso de 8 mm exofítico en el riñón derecho.
Impresión diagnóstica: Alteración difusa de la vía aérea. Imágenes de aspecto cicatricial en el lóbulo inferior izquierdo, engrosamiento pleural izquierdo y calcificaciones pleurales derechas, pueden ser postquirurgicas. Ateromatosis aórtica y de troncos principales. Lesiones focales renales bilaterales que se sugiere estudiar dirigidamente con TC de abdomen y pelvis con contraste.